INFORME DE TC DE TÓRAX
HALLAZGOS: Árbol tráqueo-bronquial principal permeable. Grandes vasos mediastínicos de trayecto y calibre normal. Escasas placas calcificadas en las paredes aorticas. No se observa imagen de trombo Insuflación pulmonar adecuada. No se observa focos de condensación. Fina banda densa de aspecto residual en el segmento medial del lóbulo medio No se observa derrame pleural. No se observa linfonodos mediastínicos aumentados de tamaño. Corazón de tamaño normal. Calcificaciones en coronaria DA
IMPRESIÓN DIAGNÓSTICA: Ateromatosis calcica aortica y coronaria.